Informe de TC de tórax
Antecedentes: Observación neumonía multilobar.
Hallazgos: Árbol traqueobronquial principal permeable. Extensos focos de condensaión en segmento anterior del lóbulo superior derecho, língula superior y en lóbulo inferior izquierdo. También se observan algunos focos en vidrio esmerilado en el lóbulo superior derecho. Bandas parenquimatosas en LM y lóbulo inferior derecho impresionan más bien de aspecto atelectásico. Nódulo pulmonar sólido redondeado y bien definido de 20 mm en el plano de la cisura izquierda. Leve derrame pleural izquierdo y láminar derecho. Pericardio con leve cantidad de líquido. Corazón de tamaño normal. Grandes vasos mediastínicos de calibre conservado. Tronco de la arteria pulmonar 29 mm. Linfonodos mediastínicos menores de 10 mm. Esqueleto torácico sin lesiones agresivas evidentes.
Impresión diagnóstica: Condensación multilobar del campo pulmonar izquierdo y pequeños focos en vidrio esmerilado en lóbulo superior derecho de aspecto infeccioso inflamatorio. Nódulo pulmonar izquierdo de naturaleza indeterminada. Leve derrame pleural bilateral y mínimo pericárdico.